TC DE TÓRAX

DESCRIPCIÓN DE HALLAZGOS:
Examen técnicamente adecuado, con buena opacificación de la arteria pulmonar y sus ramas. No se observan defectos de llene en el árbol arterial pulmonar compatibles con trombos. Tronco de la arteria pulmonar de 26 mm de diámetro. Corazón aumentado de tamaño de forma global con predominio de ambas aurículas, con relación VD/VI < Se identifica reflujo del medio de contraste a vena cava inferior y venas hepáticas que es sugerente de insuficiencia cardiaca. Grandes vasos mediastínicos sin alteraciones. Ateromatosis mixta difusa de la aorta, vasos supraaórticos y coronarias. No se observan linfonodos mediastínicos aumentados de tamaño. Moderado derrame pleural bilateral. No se identifica derrame pericárdico. Árbol traqueo-bronquial principal permeable. Pulmones sin imágenes de condensación, posee atelectasias parcial de ambos lóbulos inferiores asociada a leve vidrio esmerilado. No se reconocen nódulos pulmonares mayores de 5 mm de diámetro. Tiroides difusamente aumentada de tamaño. Esqueleto torácico sin lesiones traumáticas ni destructivas, con cambios degenerativos.

IMPRESIÓN:
Examen sin evidencias de tromboembolismo pulmonar. Cardiomegalia con algunos signos sugerentes de insuficiencia cardiaca. Difusa ateromatosis de la aorta, vasos supraaórticos y coronarias. Moderado derrame pleural bilateral. Bocio tiroideo Leve vidrio esmerilado en ambos lóbulos inferiores que podría ser segundario a hipoinsuflación.